Tomografía computada de tórax
Antecedentes clínicos: Enfisema, infarto con angioplastia en 2018.
Hallazgos: Vía aérea central permeable. No se observa condensaciones ni nódulos de morfología sospechosa. Atelectasia parcial de aspecto crónico de lóbulo medio y língula. Bandas atelectásicas también en el segmento anterior del lóbulo superior derecho. Densidades micronodulares centrolobulillares mal definidas en vidrio esmerilado en el lóbulo medio, no presentes en examen previo. Leve enfisema pulmonar paraseptal y centrolobulillar. Grandes vasos mediastínicos de calibre normal, con calcificaciones parietales en aorta y origen de los troncos supraaórticos. Corazón de tamaño normal. Calcificaciones en arterias coronarias y stent en arteria CD, no se observa derrame pericárdico. Pequeña hernia hiatal por deslizamiento. Linfonodos mediastínicos normales. No se observa lesiones óseas destructivas. Secuelas de fracturas costales anteriores derechas. Nódulo cortical renal derecho con densidad tejido adiposo, de 6 mm, compatible con angiomiolipoma.
Impresión diagnóstica: Enfisema pulmonar. Nódulos centrolobulillares en el lóbulo medio, que puede ser de origen inflamatorio. Atelectasias parciales crónicas en lóbulo medio y língula. Ateromatosis aortocoronaria. Hernia hiatal.